TC de tórax

Hallazgos:
Examen técnicamente adecuado, con buena opacificación de la arteria pulmonar y sus ramas. No se observan defectos de llene en el árbol arterial pulmonar compatibles con trombos. Tronco de la arteria pulmonar de 20 mm de diámetro. Cámaras cardiacas de tamaño conservado, con relación VD/VI menor a 1. No se identifica derrame pericárdico. Grandes vasos mediastínicos de calibre normal. No se observan linfonodos mediastínicos y axilares aumentados de tamaño. No se observa derrame pleural. Árbol traqueo-bronquial principal permeable. No se observa foco de condensación. Nódulos agrupados en el segmento apical del lóbulo superior derecho, adyacentes a la pleura, inespecíficos. En el esqueleto torácico no se identifican lesiones óseas destructivas.

Impresión diagnóstica:
Examen sin evidencias de tromboembolismo pulmonar Pequeños nódulos en el lóbulo superior derecho, indeterminados.